Hallazgos: Arbol tráqueo bronquial principal permeable. Parénquima pulmonar sin imágenes de condensación. Pequeño nódulo sólido de 5 mm. ubicado en el segmento basal posterior del lóbulo inferior derecho. Corazón de tamaño normal. No se observa derrame pericárdico. Dilatación de aorta ascendente, mide 43 mm en su región tubular. Arteria subclavia derecha aberrante con trayecto posterior al esófago. Origen anómalo de la arteria vertebral izquierda directamente del cayado aórtico. Algunas calcificaciones parietales en el cayado aórtico y arterias coronarias. Vena yugular externa izquierda desemboca en la vena yugular interna contralateral. No se observan linfonodos mediastínicos aumentados de tamaño. No se observa derrame pleural. Nódulo tiroideo derecho de 10 mm. Esqueleto torácico sin lesiones destructivas.
Impresión diagnóstica: Nódulo pulmonar derecho de naturaleza indeterminada. Dilatación leve de aorta ascendente. Ateromatosis calcificada aorto coronaria.